Informe de TC de tórax
Descripción de hallazgos: Árbol traqueo bronquial principal de calibre normal y permeable. Enfisema centro lobulillar y paraseptal, asociado a zonas de retículo intra lobulillar subpleural y bronquiolectasias por tracción. No se observa panal. Las imágenes de enfisema predomina en los lóbulos superiores. No se observan imágenes de condensación ni masas pulmonares. Existen dos nódulos uno de 7 mm y el otro de 2 mm ubicados en el segmento basal lateral del lóbulo inferior derecho. No se observa derrame pleural ni neumotórax. Aorta torácica, tronco de la arteria pulmonar y troncos arteriales supra aórticos de calibre normal. Algunas calcificaciones parietales aórticas. Corazón de tamaño normal, con calcificaciones en relación al anillo de la válvula mitral y la arteria coronaria descendente anterior. Adenopatía mediastínica pre traqueal de 12 mm en su eje menor . En cortes abdominales superiores se observa una lesión focal hipodensa hepática izquierda.
Impresión: Enfisema pulmonar. Signos de fibrosis pulmonar cortical, sin atributos de especificad, Nódulos pulmonares de naturaleza indeterminada Ateromatosis cálcica aórtica y de arterias coronarias.